TC de tórax
Antecedentes clínicos: Artritis reumatoide. Trabajo en mineria.
Hallazgos: Árbol traqueo-bronquial principal permeable. No se observan imágenes de condensación. Atelectasia subsegmentaria en língula inferior. No se observan nódulos pulmonares sospechosos mayores de 4 mm. Discreto retículo subpleural bilateral algo más acentuado en los lóbulos inferiores, con leve predominio a izquierda, sin claro gradiente ápico-basal, asociado a tenue vidrio esmerilado y pequeñas bronquiectasias y bronquiolectasias por tracción, estas últimas mayores en base pulmonar izquierda. No se observa panal. Imágenes cistoídeas aéreas algo agrupadas en el segmento superior del lóbulo inferior derecho y en el lóbulo inferior izquierdo. Superficies pleurales y pericardio sin alteraciones. Grandes vasos mediastínicos de calibre y trayecto normales. Placas ateromatosas calcificadas aórticas y en vasos supraaórticos. Tronco de la arteria pulmonar 20 mm. Corazón de tamaño normal. Tenues calcificaciones coronarias. No se observan linfonodos mediastínicos ni hiliares aumentados de tamaño. Linfonodos axilares bilaterales de morfología redondeada de hasta 10 mm, inespecíficos. Esqueleto torácico sin lesiones destructivas evidentes. Cambios degenerativos en la columna dorsolumbar.
Impresión: Signos de enfermedad pulmonar intersticial incipiente, con mínimos elementos de fibrosis (bronquiectasias). Se sugiere controlar Quistes pulmonares bilaterales. Ateromatosis aortocoronaria y de vasos supraaórticos.